INFORME DE TC DE TÓRAX

DESCRIPCIÓN DE HALLAZGOS:
Árbol tráqueo-bronquial principal permeable. Leve engrosamiento difuso de las paredes bronquiales. Grandes vasos mediastínicos de trayecto y calibre normales. No se identifica focos de condensación ni nódulos pulmonares sospechosos. No se observa derrame pleural ni pericárdico. No se identifica adenopatías mediastínicas. Corazón de tamaño normal. Fractura del séptimo arco costal anterior izquierdo, con signos de consolidación en evolución.

IMPRESIÓN DIAGNÓSTICA:
Fractura costal izquierda.